HALLAZGOS: Árbol tráqueo bronquial principal permeable. No se identifican focos de condensación, ni nódulos mayores a 4 mm. No se identifica derrame pleural. Corazón de tamaño normal. Grandes vasos mediastínicos de calibre y trayecto conservado. No se observan linfonodos mediastínicos mayores a 10 mm. No se observan lesiones óseas traumáticas ni destructivas. Se identifican tres lesiones focales hepáticas, de comportamiento hipervascular, de hasta 8 mm. Nódulos hipodensos en la glándula tiroides de forma bilateral, los cuales pueden ser caracterizados de mejor manera con ultrasonido.
IMPRESIÓN DIAGNÓSTICA: Examen sin hallazgos significativos. Nódulos tiroideos. Pequeñas lesiones focales hepáticas.